TC de tórax
Antecedentes: Daño hepático crónico. Hepatocarcinoma.
Hallazgos: No se observan focos de condensación. Nódulo de 4 mm en el lóbulo medio, de contornos bien delimitados (imagen 167). Leve reticulado subpleural bilateral con mínimos cambios sugerentes de fibrosis en los lóbulos superiores. Superficies pleurales normales. Aorta torácica y arteria pulmonar de calibre conservado. Corazón de tamaño normal. Linfonodos mediastínicos levemente aumentados de tamaño, de hasta 10 mm, homogéneos. Linfonodos hiliares prominentes, menores de 10 mm. Circulación colateral periesofágica. Fractura de la décima costilla derecha consolidada y de la novena y décima costilla izquierda con signos de consolidación. Nódulo tiroideo izquierdo de 17 mm
Impresión diagnóstica: Pequeño nódulo pulmonar derecho inespecífico. Signos de enfermedad pulmonar intersticial inicial. Linfonodos mediastínicos levemente aumentados de tamaño.